Hallazgos: Adecuado contraste de arteria pulmonar y ramas principales. No se observa defectos de llene sugerentes de trombos. Tronco de la arteria pulmonar de calibre normal, mide 19 mm. Corazón de tamaño conservado, con una relación VD - VI menor de 1. Aorta torácica de calibre normal. Neumomediastino. Aumento de tamaño de la glándula tiroides, de densidad heterogénea. Cambios post quirúrgicos en mediastino superior con signos de resección esofágica y ascenso gástrico al tórax. Catéter central derecho con extremo insinuado en aurícula derecha. Derrame pleural bilateral leve a izquierda y moderado a derecha con densidad de líquido. Moderado neumotórax derecho y leve neumotórax izquierdo. Tubo pleural derecho con extremo en la región apical y tubo pleural izquierdo co extremo en la región basal lateral. Imagen densa en el espacio pleural basal derecho inespecífica. Sonda entera avanzada a abdomen. Enfisema de partes bandas en hemitórax derecho y región cervical inferior. Vía aérea principal permeable. Tubo traqueal con extremo aproximadamente 40 mm de la carina. Atelectasia parcial de los lóbulos inferiores y lóbulo medio.
Impresión: Examen sin evidencias de tromboembolia pulmonar. Hidroneumotórax bilateral, mayor a derecha. Atelectasias bibasales y de lóbulo medio. Neumomediastino. Enfisema de partes blandas de hemitórax derecho y región cervical. Bocio nodular. Cambios post quirúrgico mediastínicos.